TC de tórax

Hallazgos:
Vía aérea central permeable. Parénquima pulmonar poco insuflados, área de fibrosis localizada en relación a osteofitos vertebrales en la región medial del lóbulo inferior derecho con aspecto de fibrosis posicional. Vía aérea central permeable. No se demostró áreas de condensación, ni nódulos pulmonares sospechosos. El corazón y los grandes vasos mediastino son de calibre y trayecto normal, calcificación leve de la aorta y las coronarias. No se demostró adenopatías mediastínicas. Las superficies pleurales, y el pericardio no muestran alteraciones. En la estructura ósea del tórax no se reconoce lesiones destructivas.

Impresión diagnóstica:
Sin evidencia de diseminación torácica, discreta ateromatosis cálcica aortocoronaria.